HALLAZGOS:
Árbol traqueo-bronquial principal permeable. No se observan focos de condensación. Persiste nódulo sólido de 4 mm en el segmento posterior del LSD (imagen 93), sin cambios. Además, se observa pequeña imagen nodular 2-3 mm en segmento superior del LID (Imagen 145), sin cambios. Atelectasia subsegmentaria en língula. Superficies pleurales y pericardio sin alteraciones. Corazón de tamaño normal. Grandes vasos mediastínicos de trayecto y calibre normales. No se observan linfonodos mediastínicos aumentados de tamaño. Esqueleto torácico sin evidencia de lesiones traumáticas ni destructivas. Reservorio de quimioterapia pectoral derecho, conectado a catéter yugular derecho, con extremo distal en vena cava superior.

IMPRESIÓN:
Pequeño nódulo pulmonar derecho sin cambios.